Informe de TC de tórax
Descripción de hallazgos: Vía aérea principal permeable. Engrosamiento nodular calcificado de la porción cartilaginosa de la tráquea, especialmente en el segmento medio. Bronquiectasias cilíndricas y quísticas en los lóbulos superiores y, en menor medida, en el lóbulo medio, con algunos tapones mucosos hacia distal. Nódulos centrolobulillares mal definidos, la mayoría con morfología de “árbol en brote” en lóbulos superiores, lóbulo medio y, en menor medida, en segmentos superiores de los lóbulos inferiores, asociados a pequeño foco de relleno alveolar periférico en el segmento medial del lóbulo medio. Cambios de aspecto secuelar post actínico pulmonares apicales. No se observa derrame pleural. Superficie pleural lisa. Grandes vasos mediastínicos permeables y de calibre conservado. Dilatación de arterias bronquiales hasta 3 mm. Corazón de tamaño normal, no se observa derrame pericárdico. Linfonodos mediastínicos de tamaño normal. Esqueleto torácico sin lesiones infiltrativas.
Impresión: Bronquiectasias y signos de bronquiolitis infecciosa bilateral. Pequeño foco de relleno alveolar del lóbulo medio. Engrosamiento nodular parietal de la tráquea compatible con traqueobroncopatía osteocondroplástica. Leve dilatación de arterias bronquiales.